HALLAZGOS: Árbol tráqueo-bronquial principal permeable, con algunas secreciones en el lumen de la tráquea. Neumotórax izquierdo de moderada cuantía asociado a moderado derrame pleural discretamente hiperdenso. Condensación y atelectasia de los segmentos basales posteriores lateral del lóbulo inferior izquierdo. Opacidad alveolar alargada periférica en el segmento apicoposterior de lóbulo superior izquierdo. Enfisema de partes blandas de la pared toracoabdominal izquierda y cervical. Foco de enfisema pulmonar paraseptal apical derecho alargado, de aproximadamente 41 mm. Corazón de tamaño normal. Pericardio sin alteraciones. Grandes vasos mediastínicos de calibre y trayecto normal. No se observa linfonodos mediastínicos aumentados de tamaño. Se observan fracturas dobles de los arcos costales posterior y lateral 7mo y 8vo izquierdos y dobles de los arcos posteriores 9º y 10º izquierdos. Pequeña fractura no desplazada del sexto arco costal lateral izquierdo. La fractura posterior del 7º arco presenta cierto grado de impactación y conminución. Los restantes rasgos de fractura no muestran desplazamientos significativos
IMPRESIÓN: Hemoneumotórax izquierdo moderado, asociado a moderado a severo enfisema de partes blandas ipsilateral y cervical. Signos de contusión pulmonar del lóbulo inferior izquierdo y segmento apicoposterior de lóbulo superior izquierdo. Fracturas costales izquierdas según lo descrito Foco de enfisema pulmonar apical derecho que puede ser de origen residual.